Tomografía computada de tórax
Hallazgos: Pulmones adecuadamente insuflados, sin imágenes de condensación. Nódulo espiculado de 17 mm en el lóbulo superior izquierdo sin cambios significativos respecto a estudio previo. La masa peribroncovascular descrita en el lóbulo superior derecho persiste de similar tamaño respecto a control anterior, mide 38 mm. Ambas lesiones rodean estructuras bronquiales, causando atelectasias subsegmentarias Aumento de tamaño de nódulo paracisural en el lóbulo medio, mide 5 mm, antes medía 3,5 mm. Pequeños nódulos subpleurales, sin cambios respecto a estudio previo. Superficies pleurales y pericardio sin alteraciones. Silueta cardiaca de tamaño normal.- Grandes vasos mediastínicos de calibre y trayecto normales. Estabilidad de las lesiones escleróticas de la columna vertebral, esternón y costales. Nódulo tiroideo izquierdo de 13 mm, sin cambios.
Impresión diagnóstica: Nódulo pulmonar derecho que ha aumentado de tamaño respecto a control previo. Nódulo pulmonar izquierdo y masa pulmonar derecha sin cambios significativos. Lesiones óseas escleróticas sin cambios. Nódulo tiroideo izquierdo.